Tomografía computada de tórax
Descripción de hallazgos: Árbol traqueo- bronquial principal permeable. Ascenso del hemidiafragma derecho y disminución de volumen en el lóbulo inferior y lóbulo medio, sin cambios. Han aparecido opacidades pulmonares de relleno alveolar de distribución parcheada, periféricas y peribroncovasculares en los lóbulos superiores, el lóbulo medio, língula y lóbulos inferiores, algo mayor a derecha, asociado a dilatación bronquial, algunos de morfología arrosariada, lo que sugiere algún grado de organización o fibrosis en los segmentos comprometidos. También se observan pequeñas opacidades nodulares, de predominio peribronquial en las regiones superiores. No se observa panal o signos de atrapamiento aéreo. Superficies pleurales y pericardio sin alteraciones. Corazón de tamaño normal. Leve cantidad líquido pericárdico. Grandes vasos mediastínicos de calibre y trayecto normales. Ateromatosis aórtica. No se observan linfonodos mediastínicos mayores de 10 mm. Esqueleto torácico sin lesiones traumáticas ni destructivas. Reservorio de quimioterapia con extremo distal en vena cava superior.
Impresión diagnóstica: Signos enfermedad pulmonar intersticial con patrón sugerente de neumonía organizada. En el diagnóstico diferencial puede mencionarse una neumonía intersticial no específica. Dado el contexto temporal estas alteraciones pueden ser secundarias a toxicidad a quimioterapia.